Antecedentes: Síndrome distress respiratorio agudo. Se dispone examen del 14-6-19 para comparar.
Hallazgos: Examen limitado por artefacto de movimiento. Vía aérea principal permeable, con cánula traqueal a 45 mm de la carina. Diminución de los cambios inflamatorios adyacentes a la cánula de traqueostomía. No se han agregado focos de condensación. Discreto engrosamiento septal liso en lóbulos superiores, de aspecto congestivo. Opacidades en vidrio esmerilado en ambas bases de aspecto hipoventilatorio. No se observa derrame pleural ni pericárdico. Grandes vasos mediastínicos de calibre y trayecto normal. Corazón de tamaño normal. No se observan adenopatías en mediastino. Catéteres venosos centrales y sonda de alimentación, sin cambios. Resto del estudio sin nuevos hallazgos.
Impresión: No se han agregado condensaciones pulmonares. Algunos signos de congestión. Resto sin cambios.